DESCRIPCIÓN DE HALLAZGOS:
Examen técnicamente adecuado, con buena opacificación de la arteria pulmonar y sus ramas. Extensos defectos de llene endovascular bilateral de ramas de la arteria pulmonar, de predominio central, que a derecha compromete desde su origen la rama segmentaria para el lóbulo inferior, la cual se asocia a secundaria opacidad parenquimatosa basal posterior, compatible con área de infarto. A izquierda se observan defectos de llene centrales en el origen de la bifurcación del tronco principal y nacimiento de las ramas segmentarias lobares. Opacidad parenquimatosa triangular basal posterior izquierda, que pudiese corresponder a zona de infarto pulmonar. Tronco de la arteria pulmonar de 28 mm de diámetro. Aumento de diámetro de cámaras cardiacas derechas. No se observan linfonodos mediastínicos aumentados de tamaño. Superficies pleurales y pericardio sin alteraciones. Árbol traqueo-bronquial principal permeable. No se observan nódulos pulmonares sospechosos. Esqueleto torácico sin lesiones.

IMPRESIÓN:
Tromboembolismo pulmonar agudo bilateral, asociada a zonas de infarto parenquimatoso bilateral de mayor magnitud en la base pulmonar derecha. Signos de sobrecarga del ventrículo derecho.